TC de tórax

Descripción de hallazgos:
Aorta y arteria pulmonar permeables, de calibre normal. Corazón de tamaño normal. En relación al hilio derecho se observa una masa de aproximadamente 3,2 x 5 cm, con áreas necróticas, que estenosa la rama lobar del lóbulo superior de la arteria pulmonar y el bronquio intermedio. Se observan algunos linfonodos subcarinales y pretraqueales superiores. No se observa focos de condensación pulmonar ni compromiso pulmonar intersticial. No se observa derrame pleural ni pericárdico, ni compromiso intersticial pulmonar.

Impresión:
Masa hiliar derecha, considerar entre los diagnósticos diferenciales tuberculosis y linfoma.